TC DE TÓRAX

HALLAZGOS:
Vía aérea principal permeable, de paredes engrosadas en forma difusa. Tapones mucosos de la vía aérea distal de lóbulo medio, língula y lóbulos inferiores. Leve enfisema pulmonar paraseptal. Opacidades de relleno alveolar nodulares de márgenes mal definidos peribroncovasculares en los segmentos posterior y apical del lóbulo superior derecho y en el lóbulo inferior izquierdo, rodeadas de vidrio esmerilado. Micronódulos centrolobulillares periféricos en vidrio esmerilado en los lóbulos superiores, posiblemente bronquiolitis respiratoria en relación con hábito tabáquico. No se observa derrame pleural. Grandes vasos mediastínicos de calibre normal. Corazón de tamaño normal, no se observa derrame pericárdico. Escasa cantidad tejido tímico en mediastino anterior, posiblemente por hiperplasia. No se observa adenopatías. No se identifica lesiones óseas de aspecto agresivo. Leve disminución de altura anterior de cuerpos vertebrales T8 y T9.

IMPRESIÓN DIAGNÓSTICA:
Focos de relleno alveolar en lóbulo superior derecho y lóbulo inferior izquierdo, posiblemente de origen inflamatorio - infeccioso. Leve enfisema pulmonar.